TC de tórax

Antecedentes clínicos:
Obs Masa pulmonar.

Descripción de hallazgos:
Tráquea y bronquios permeables. Engrosamiento bronquial bilateral de predominio central. Tenue enfisema pulmonar centrolobulillar. No se observan focos de condensación ni nódulos sospechosos. Aumento atenuación en vidrio esmerilado periférico bilateral, asociado a retículo intralobulillar mayor en la regiones inferiores. Se asocia leve dilatación bronquial, sin panalización. No se observan micro nódulos o imágenes sugerentes de atrapamiento aéreo. Superficies pleurales normales, sin derrame. Aorta torácica y arteria pulmonar de calibre conservado. Placas de calcio en la pared aórtica y arterias coronarias. Corazón de tamaño normal. No se observan adenopatías hiliares o mediastínicas. Linfonodos cervicales inferiores y axilares normales. Estructura ósea sin lesiones destructivas o infiltrativas.

Impresión diagnóstica:
Examen sin hallazgos sugerentes de enfermedad neoplásica en el tórax. Signos inflamatorios bronquiales. Signos de enfermedad pulmonar intersticial con patrón radiológico indeterminado.